TC de tórax
Hallazgos: Línea venosa yugular izquierda, con extremo en vena subclavia derecha. Árbol traqueo-bronquial principal permeable. Atelectasia cicatricial global del pulmón izquierdo. Pulmón derecho hiperexpandido en forma secundaria, con múltiples opacidades en vidrio esmerilado parcheadas y distribuidas en todo el campo pulmonar, con una condensación en el segmento basal posterior del lóbulo inferior. Densidad lineal de aspecto cicatricial en el lóbulo superior derecho. Numerosas bronquiectasias, bronquiolectasias, con impactación mucosa y atelectasias subsegmentarias en todos los lóbulos, de predominio basal. Leve derrame pleural derecho. Pericardio sin alteraciones. Corazón de tamaño normal, traccionado hacia el hemitórax izquierdo. Grandes vasos mediastínicos de calibre normales. No se observan linfonodos mediastínicos aumentados de tamaño. Esqueleto torácico sin lesiones traumáticas ni infiltrativas evidentes.
Impresión: Atelectasia cicatricial del pulmón izquierdo. Bronquiectasias multilobar. Opacidades pulmonares derechas multifocales posiblemente en un contexto inflamatorio-infeccioso. Derrame pleural derecho laminar.